Informe de TC de tórax
Descripción de hallazgos: Vía aérea principal permeable. Se instalado tubo de drenaje pleural con extremo distal en cisura mayor. Disminución significativa del derrame pleural derecho, actualmente de leve cuantía, con densidad predominante de agua y algunos focos hiperdensos en el aspecto declive que pueden corresponder a restos hemáticos. Pequeñas áreas de engrosamiento nodular pleural en el aspecto anterior del lóbulo medio y en el lóbulo superior derecho. Significativa reexpansión del lóbulo superior derecho y del segmento superior del LID con persistencia de atelectasia casi completa de los segmentos basales. Adecuado realce de los segmentos atelectasiados. No se observan focos de condensación. Nódulo pulmonar sólido y espiculado en del lóbulo superior derecho de 19mm. Áreas de opacidad vidrio esmerilado y engrosamiento septal liso en el lóbulo medio y en el lóbulo superior derecho, posiblemente en contexto de hipoinsuflación y congestión. Leve neumotórax derecho anterior. Corazón de tamaño normal. Relación VD/VI < 1. Persiste el leve derrame pericárdico. Grandes vasos mediastínicos de trayecto y calibre conservados. En este estudio no dirigido se observa dudoso defecto de llene la arteria pulmonar del segmento basal lateral izquierdo que puede estar en contexto de pequeños trombos o artefacto de flujo, y que no era visible en estudio angiográfico previo reciente. Adenopatías mediastínicas y paraesofágicas sin variaciones. Aumento de grosor y atenuación de las partes blandas de la pared costal en región mamaria derechas de aspecto edematoso, que determina separación los planos musculares este nivel. Esqueleto torácico sin lesiones infiltrativas evidentes. Secuelas de fracturas costales de las sexta y séptima costillas derechas.
Impresión diagnóstica: Lesión nodular pulmonar derecha de aspecto metastásico. Engrosamiento pleural derecho de aspecto neoplásico. Hallazgos en arteria segmentaria basal lateral izquierda puede corresponder a un trombo o ser de origen artefactual. Se sugiere control. Leve neumotórax derecho. Disminución del derrame pleural derecho, con algunos signos de congestión pulmonar. Importantes cambios de aspecto edematoso de la pared torácica derecha